Informe de TC de tórax

Hallazgos:
Árbol traqueo-bronquial principal permeable. Leve ascenso de la cúpula frénica izquierda. No se observa imágenes de condensación. Escaso vidrio esmerilado subpleural en el aspecto medial y posterior del lóbulo inferior derecho, inespecífico, pudiera ser hipoventilatorio. Atelectasias en banda del segmento medial del LM, língula y bibasales. Engrosamientos pleuropulmonares posteriores en los ápices, inespecíficos Nódulo pulmonar sólido subpleural de morfología poligonal, del segmento lateral del LM, sugerente de linfonodo. No se observa nódulos pulmonares de carácter sospechoso. No se observa derrame pleural. Corazón de tamaño normal. Pericardio fino. Grandes vasos mediastínicos de trayecto y calibre normales. Calcificaciones parietales en el arco aórtico. Linfonodos paracardíacos bilaterales de hasta 6 mm. No se observa otros linfonodos aumentados de tamaño. Esqueleto torácico sin evidencia de lesión traumática ni destructiva.

Impresión:
Linfonodos paracardíacos discretamente aumentados de tamaño. Ateromatosis aórtica.